TOMOGRAFÍA COMPUTADA DE TÓRAX
DESCRIPCIÓN DE HALLAZGOS: El presente estudio muestra estabilidad del nódulo en el segmento anterior del lóbulo superior izquierdo y del nódulo subpleural en el segmento superior del lóbulo inferior derecho, Se hn resuelto parcialmente las opacidades nodulares focales adyacentes a la cisura menor. No han aparecido nuevos nódulos pulmonares. Superficies pleurales sin engrosamientos o derrame. No se observa linfonodos mediastínicos aumentados de tamaño. Esqueleto torácico sin lesiones traumáticas ni infiltrativas evidentes. Cambios postquirúrgicos en relación al esófago-entero anastomosis, sin variaciones. Marcapaso sobre el músculo pectoral izquierdo, con cables continuos y con su extremo distal situado en el VD. El resto del estudio no ofrece nuevos hallazgos para consignar.
IMPRESIÓN: Control de cáncer de la unión gastro-esofágica Nódulos pulmonares sin variaciones. Disminución de las opacidades focales adyacentes a la cisura menor.